Tomografía computada de tórax

Hallazgos:
Artefactos por movimiento que dificulta la exploración del examen. Áreas en vidrio esmerilado en tercio medio e inferior en forma bilateral, mayor a izquierda. Condensación y disminución de volumen pulmonar en ambas bases. Bronquio intermedio presenta obstrucción mucosa que determina condensación y atelectasia del lóbulo inferior derecho. Se observa leve dilatación bronquial y presenta dos lesiones quísticas pulmonares en el hemitórax izquierdo. Arteria pulmonar dilatada, mide 31 mm a nivel de la bifurcación. Aorta elongada, de calibre normal, con calcificaciones parietales. Vasos supraaorticos y coronarias con calcificaciones parietales. Corazón aumentado de tamaño, predominantemente en cámaras izquierdas. Válvula mitral con calcificaciones en el anillo. Leve derrame pericardico. Leve derrame pleural bilateral. Linfonodo paratraqueal derecho de 10 mm. En cortes de abdomen se observa vesicula con imagen redondeada de 36 mm. en su interior con calcificaciones. Lesiones hipodensas dependientes del riñon derecho.

Impresión diagnóstica:
Areas en vidrio esmerilado que pueden estar en el contexto de neumonia viral. Impactación mucosa y atelectasia de lóbulos inferiores. Aumento de calibre del tronco de la arteria pulmonar. Leve derrame pleural bilateral. Colelitiasis.